TC de tórax

Hallazgos:
Masa pulmonar en el lóbulo inferior derecho , de aproximadamente 5.9 cm. de diámetro en el eje mayor, comprometiendo el segmento superior y segmento basal medial, . Amputa el bronquio subsegmentario medial del segmento superior y el bronquio basal medial a nivel de su origen. Desplaza y engloba parcialmente el bronquio del segmento basal posterior. Contacta ampliamente con la superficie mediastínica paravertebral (5,7 cm), sin identificarse una clara interfase de separación con la pared del esófago en algunas zonas. La vena acigos y la aorta descendente conservan un plano de tejido adiposo que las separa de esta masa. También contacta ampliamente la pared posterior de la aurícula izquierda y la vena pulmonar inferior. No se observa compromiso lítico de la vértebra adyacente. Las estructuras vasculares mediastínicas no presentan alteración. No se observa linfonodos mediastínicos aumentados de tamaño. Cámaras cardíacas de tamaño normal. No se observa derrame pleural.

Impresión:
Masa pulmonar del lóbulo inferior derecho.